HALLAZGOS: Examen técnicamente limitado por poca opacificación de la arteria pulmonar y sus ramas. En este contexto se observa un dudoso defecto de llene de la arteria segmentaria para el segmento basal posterior del lóbulo inferior derecho. Tronco de la arteria pulmonar de 25 mm de diámetro. Cámaras cardiacas de tamaño conservado, con relación VD/VI < 1. Grandes vasos mediastínicos sin alteraciones. Ateromatosis aórtica. Recambio valvular aórtico. No se observan linfonodos mediastínicos aumentados de tamaño. Superficies pleurales y pericardio sin alteraciones. Árbol traqueo-bronquial principal permeable. Permanecen estables los cambios cicatriciales residuales en lóbulo superior derecho, língula y lóbulo inferior izquierdo. No han aparecido focos de condensación. Esqueleto torácico sin lesiones. En segmento visible del abdomen destaca signos de daño hepático crónico.
IMPRESIÓN: Examen técnicamente limitado, con imagen dudosa de efecto de llene arteria segmentaria para lóbulo inferior derecho que puede corresponder a un tromboembolismo pulmonar agudo. Cambios post parenquimatosos de aspecto cicatriciales, sin cambios con respecto estudio previo. Daño hepático crónico.